TC de tórax
Hallazgos: Examen limitado por artefacto de movimiento respiratorio. Árbol traqueo-bronquial principal permeable. Foco de condensación en segmento superior del lóbulo inferior derecho. Atelectasia cicatricial del lóbulo medio derecho. Opacidad mal definida con disminución de volumen del segmento basal del lóbulo inferior izquierdo y bien definida basal derecha. Foco de relleno alveolar bien delimitado del segmento apical del lóbulo superior derecho, sin cambios respecto estudio previo. Quiste pulmonar izquierdo de contenido aéreo. No se observan nódulos mayores a 6 mm. No se observa derrame pleural ni pericárdico. Corazón de tamaño global conservado. Grandes vasos mediastínicos de trayecto y calibre normales. Adenopatía subcarinal de hasta 12 mm en el eje corto. Esqueleto torácico cambios degenerativos.
Impresión: Foco de condensación lóbulo inferior derecho, compatible con neumonía. Foco de bronquiolitis y opacidad basal izquierda, aspecto inflamatorio - Infeccioso. Atelectasia cicatricial del lóbulo medio y segmentaria del lóbulo inferior derecho. Foco de relleno alveolar seudonodular del lóbulo superior derecho, sin cambios. Quiste pulmonar izquierdo de contenido aéreo. Adenopatía mediastínica de aspecto reactivo. Controlar evolución.